Tomografía computada de tórax

Hallazgos:
Cánula de traqueostomía con extremo distal 34 mm sobre la carina. Árbol traqueo-bronquial principal permeable con algunas secreciones en los bronquios segmentarios los segmentos basales bilaterales. No se observan focos de condensación ni nódulos pulmonares de aspecto sospechoso. Atelectasias de los segmentos basales de los lóbulos inferiores Derrame pleural bilateral moderado, sin cambios. Grandes vasos mediastínicos de calibre normal. Placas calcificadas en aorta, vasos supraaórticos y coronarias. Corazón de tamaño normal. No se identifica derrame pericárdico. Se ha hecho evidente un engrosamiento focal anterior del pericardio de 4 mm de espesor, inespecífica. No se identifica linfonodos mediastínicos aumentados de tamaño. No se observan lesiones óseas de aspecto agresivo. Sonda de alimentación con extremo distal en estómago. Catéter epicutáneo derecho con extremo en aurícula derecha.

Impresión:
Moderada cantidad de derrame pleural bilateral, sin cambios. Ateromatosis aórtica, coronaria y vasos supraaórticos.